Tomografía computada de tórax

Descripción de hallazgos:
Se logra adecuado contraste a nivel de arteria pulmonar y ramas segmentarias. Defectos de llene endoluminales de ubicación central compatibles con trombos que comprometen la arteria pulmonar derecha, arteria del lóbulo superior derecho, ramas segmentarias basal posterior y lateral del LID. A izquierda compromete la bifurcación de la arteria pulmonar izquierda, la arteria para la língula, arteria del LII y ramas segmentaria anteromedial del LII. Arteria pulmonar a nivel de la bifurcación de calibre normal, mide 24 mm. Cámaras cardiacas de tamaño normal, sin desviación de septo y con relación VD/VI menor a 1. Árbol tráqueo-bronquial principal permeable. Grandes vasos mediastínicos de trayecto y calibre normal. En el LID se observa un área en vidrio esmerilado con burbujas aéreas en su interior, de base pleural. Existe otro foco de similares características en el segmento anteromedial del LII. Focos de condensación bibasales, mayor a derecha. Leve derrame pleural bilateral, mayor a derecha. No se observa linfonodos mediastínicos aumentados de tamaño.

Impresión:
Signos de tromboembolismo pulmonar de aspecto reciente que compromete ramas lobares y segmentarias bilaterales, asociado a focos parenquimatosos sugerentes de infarto pulmonar en ambos lóbulos inferiores. Sin signos de sobrecarga ventricular derecha. Leve derrame pleural bilateral, mayor a derecha.